Informe de TC de tórax

Antecedentes:
Tumor temporal en estudio, Obs metástasis, cáncer renal, nefrectomizado. Se cuenta con tomografía de tórax de 2016.

Descripción de hallazgos:
Vía aérea principal permeable. No se observa focos de condensación ni nódulos pulmonares sospechosos. Leve a moderado enfisema pulmonar centrolobulillar. No se identifica derrame pleural. Grandes vasos mediastínicos permeables. Aumento de calibre de la aorta ascendente hasta 45 mm. Placas de ateroma parcialmente calcificadas parietales aórticas, con placas hipodensas de superficie ulcerada en la aorta descendente. La aorta descendente distal también está aumentada de calibre hasta 40 mm. Tronco arterial pulmonar de calibre normal. Corazón de tamaño conservado. Calcificaciones coronarias. No se observa derrame pericárdico. No se observa adenopatías mediastínicas. Esqueleto torácico sin lesiones de tipo infiltrativo.

Impresión diagnóstica:
Enfisema pulmonar. Dilatación de aorta ascendente y descendente torácica. Ateromatosis aortocoronaria.